Hallazgos: Árbol traqueo-bronquial principal permeable. Escasas secreciones en bronquio para segmento inferior de la língula. Tubo endotraqueal a 50 mm de la carina, bien posicionado. Han disminuido las áreas de relleno alveolar en ambos lóbulos inferiores. Nódulo pulmonar sólido de 9 mm en segmento anterior del lóbulo superior izquierdo. (Imagen 133), sin cambios. Disminución del derrame pleural bilateral en comparación a estudio previo, manteniéndose de leve cuantía. Corazón de tamaño normal, actualmente con leve derrame pericárdico. Catéter venoso central izquierdo con extremo distal en vena baquiocefálica izquierda. Sonda enteral con extremo distal en cuerpo de estómago. Resto sin cambios.
Impresión: Disminución de los focos de rellene alveolar bibasales y del derrame pleural bilateral en comparación a estudio previo. Disminución del derrame pericárdico, actualmente de leve cuantía. Nódulo pulmonar izquierdo sin cambios.